INFORME DE TC DE TÓRAX

HALLAZGOS:
Vía aérea principal permeable. No se observa focos de condensación ni nódulos de carácter sospechoso. Tampoco derrame pleural. Grandes vasos mediastínicos de calibre conservado, mínima calcificación parietal de la raíz aórtica. No se observa calcificaciones en la aorta ascendente. Corazón de tamaño normal, no se observa derrame pericárdico. No se identifican adenopatías ni lesiones óseas de carácter agresivo.

IMPRESIÓN:
Mínima calcificación parietal aórtica